Informe de TC de tórax

Hallazgos:
No se observan defectos de llene en el territorio vascular pulmonar. La arteria pulmonar principal mide 2,6 cm. Corazón aumentado de tamaño a expensas principalmente de la aurícula izquierda. La relación VD - VI es menor de 1. Calcificaciones en el anillo de la válvula mitral. La aorta ascendente mide 32 mm y la aorta descendente 24 mm. Calcificaciones parietales aórticas y en arterias coronarias. Linfonodos mediastínicos de tamaño normal. Tráquea y bronquios permeables y de calibre normal. Engrosamiento bronquial en los lóbulos inferiores. Banda atelectásica basal bilaterales y condensación subpleural posterior. Superficies pleurales normales.

Impresión diagnóstica:
Examen sin evidencias de tromboembolismo pulmonar. Cardiomegalia. Ateromatosis aórtica y de arterias coronarias. Bandas atelectásicas bilaterales.